Informe de TC de tórax

Hallazgos:
Árbol tráqueo bronquial principal permeable. Grandes vasos mediastínicos de trayecto y calibre normal. Calcificaciones parietales del arco aortico. No se observa linfonodos mediastínicos aumentados de tamaño. Pequeñas opacidades focales en vidrio esmerilado en segmento anterior y apicoposterior de lóbulo superior izquierdo. No se observa nódulos pulmonares. Cámaras cardíacas de tamaño normal. No se observa derrame pleural. No observo lesiones en el esqueleto visible. Catéter de quimioterapia con extremo distal en vena cava superior.

Impresión:
Sin evidencias de diseminación pulmonar o mediastínica de su enfermedad de base. Pequeñas opacidades en vidrio esmerilado en el lobulo superior izquierdo de naturaleza indeterminada, posiblemente inflamatorias-infecciosas.